Hallazgos: Examen técnicamente adecuado, con buena opacificación de la arteria pulmonar y sus ramas. No se observa defectos de llene en el árbol arterial pulmonar compatibles con trombos. Tronco de la arteria pulmonar aumentado de calibre, mide 33 mm de diámetro. Corazón de tamaño conservado. Relación VD/VI < 1. Leve derrame pericárdico. Calcificación del anillo mitral. Dilatación de la aorta ascendente hasta 49 mm. Extensa ateromatosis de las arterias coronarias, en el arco aórtico, ramas supra-aórticas, aorta descendente, aorta abdominal y sus ramas. No hay representación de la vena yugular interna izquierda, la vena subclavia izquierda es pequeña y se observa desarrollo de circulación colateral en la pared torácica superior izquierda. Linfonodos mediastínicos de hasta 11 mm. Algunos linfonodos en la cadena mamaria interna derecha, el mayor de 5 mm. Cambios postquirúrgicos de segmentectomía en el LID, asociado a moderado derrame pleural derecho loculado, con el realce de las hojas pleurales y burbujas en su interior, que determina atelectasia parcial del lóbulo medio e inferior ipsilateral. Escaso derrame pleural derecho. Neumotórax derecho leve. Enfisema de las partes blandas del hemitórax derecho. Árbol traqueo-bronquial principal permeable. Bronquiectasias en lóbulo superior izquierdo y lóbulos inferiores. Enfisema paraseptal y centrolobulillar leve. Esqueleto torácico sin lesiones traumáticas ni infiltrativas evidentes. Puente óseo entre quinto y sexto arcos costales anteriores derechos. Mínima disminución de altura anterior de cuerpos vertebrales dorsales medios. Masa con densidad partes blandas de 38 mm en su eje mayor en el plano axial en la región axilar izquierda, con discreto aumento de densidad tejido adiposo circundante y algunos linfonodos regionales levemente aumentados de tamaño. Atrofia del parénquima renal izquierdo, con quistes corticales y parapiélicos. Lesión focal hipodensa de aspecto quístico en el bazo de 11 mm.
Impresión: Examen sin evidencia de tromboembolismo pulmonar. Empiema loculado de moderada cuantía y leve neumotórax a derecha. Dilatación de la aorta ascendente. Aumento de diámetro de la arteria pulmonar. Ateromatosis aorto-coronaria. Enfisema pulmonar. Bronquiectasias en lóbulo superior izquierdo y lóbulos inferiores. Signos de trombosis venosa crónica yugular interna izquierda. Masa de partes blandas axilar izquierda, puede corresponder a adenopatía.